Hallazgos:
Árbol traqueo- bronquial principal permeable. Moderado neumotórax izquierdo. Tubo de drenaje en región anterior del espacio pleural del lóbulo superior derecho. No se observa focos de condensación ni nódulos sospechosos. Atelectasia parcial del lóbulo inferior izquierdo, basales derechas y subsegmentarias del lóbulo superior izquierdo. No se observa derrame pleural. Corazón de tamaño normal. No se observa derrame pericárdico. Aorta torácica de trayecto y calibre normal. Vena innominada con trayecto retroaórtico. No se observa linfonodos mediastínicos aumentados de tamaño. Esqueleto torácico sin lesiones traumáticas ni destructivas. Leve enfisema de partes blandas en la pared torácica izquierda.

Impresión:
Moderado neumotórax izquierdo.